TC de tórax
Hallazgos: Árbol traqueo-bronquial principal permeable. No se observan focos de condensación. Tenue aumento de la densidad en vidrio esmerilado de distribución peribroncovascular y hacia los lóbulos inferiores, inespecífico, puede ser hipoventilatorio. Algunos nódulos pulmonares en vidrio esmerilado bilaterales, con predominio en lóbulo superior derecho de hasta 6 mm, ya presentes en estudio previo, sin cambios de tamaño ni morfología. No han aparecido nuevos nódulos. Bandas atelectásicas en ambos lóbulos inferiores. Superficies pleurales sin alteraciones. Cisura accesoria en el LSI. Corazón de tamaño normal. Se ha resuelto el leve derrame pericárdico visto en estudio previo. Grandes vasos mediastínicos de calibre conservado. Algunas placas calcificadas en el arco aórtico, aorta descendente, en el origen del tronco braquiocefálico y subclavia izquierda. No observo adenopatías mediastínicas, hiliares ni axilares. Fractura con colapso del cuerpo vertebral L1, con tejido de partes blandas asociado y extensión al canal raquideo, sin cambios.
Impresión: Nódulos pulmonares en vidrio esmerilado estables. Ateromatosis aórtica y de vasos supraaórticos.